Hallazgos: Árbol traqueo-bronquial principal permeable. Pulmones sin imágenes de condensación ni nódulos de aspecto sospechoso. Superficies pleurales y pericardio sin alteraciones. Corazón de tamaño normal. Grandes vasos mediastínicos de trayecto y calibre normales. No se observan linfonodos mediastínicos aumentados de tamaño. Esqueleto torácico sin lesiones destructivas ni infiltrativas. Cambios degenerativos de segmentos dorsales medios. Nódulos tiroideos hipodensos de hasta 4 mm en el lóbulo izquierdo.
Impresión diagnóstica: Examen sin evidencias de diseminación torácica de primario conocido. Nódulos tiroideos.